Informe de TC de tórax

Descripción de hallazgos:
Vía aérea principal permeable. No se observa condensación. Leve dilatación e irregularidad de las paredes bronquiales en segmento superior del lóbulo inferior izquierdo y en la língula, asociado disminución de la densidad parénquima este nivel, con aspecto de cambios obstructivos de la vía aérea distal. Tres nódulos menores de 3 mm en el segmento posterior del LSD (imágenes 67, 70 y 73) y un nódulo de 2 mm en el segmento apicoposterior del LSI (imagen 49). Dilatación del tronco de la arteria pulmonar, mide 31 mm. Resto de grandes vasos mediastínicos de trayecto y calibre conservado. Corazón de tamaño normal. Calcificaciones parietales en aorta y coronarias. Pleura y pericardio sin alteraciones evidentes. No se observa linfonodos mediastínicos aumentados de tamaño. Esqueleto torácico sin lesiones traumáticas ni infiltrativas Cambios degenerativos discales de la columna dorsal.

Impresión diagnóstica:
Pequeños nódulos inespecíficos, posiblemente benignos. Dilatación del tronco de la arteria pulmonar. Signos de obstrucción de la vía aérea distal en el pulmón izquierdo según lo descrito. Ateromatosis aortocoronaria.